Informe de TC de tórax
Descripción de hallazgos: Tráquea y bronquios principales permeables. Secreciones en el lumen traqueal. Engrosamiento difuso de paredes bronquiales en las regiones centrales de ambos pulmones. Moderado enfisema pulmonar centro-lobulillar y paraseptal, especialmente destacado en el lóbulo inferior izquierdo. Condensación subpleural basal posterior derecho asociado a banda lineal parenquimatosa. Nódulo calcificado en el lóbulo inferior izquierdo de 5 mm. Grandes vasos de configuración y calibre normal. Ateromatosis aórtica y de arterias coronarias. Corazón de tamaño conservado. No se observan linfonodos lineales o mediastínicos aumentados de tamaño. Hígado de contorno nodular y con aumento relativo de tamaño del lóbulo izquierdo con aspecto de daño hepático crónico.
Impresión: Moderado enfisema pulmonar. Engrosamiento difuso de paredes bronquiales. Pequeña condensación basal posterior derecha subpleural. Ateromatosis aórtica y de arterias coronarias. Signos de daño hepático crónico.